Informe de TC de tórax

Hallazgos:
Árbol traqueo-bronquial principal permeable. Pulmones sin imágenes de condensación ni nódulos sospechosos. Opacidades nodulares apicales bilaterales, de hasta 12 mm a derecha, de aspecto residual, sin cambios. Atelectasias subsegmentarias en el lóbulo inferior derecho. Diminución significativa del derrame pleural derecho, actualmente de leve cuantía, sin signos de tabicación ni engrosamiento nodular evidente. No se observa derrame pericárdico. Corazón de tamaño normal. Grandes vasos mediastínicos de trayecto y calibre normales. Ateromatosis coronaria. No se observan adenopatías mediastínicas. Esqueleto torácico sin lesiones traumáticas ni infiltrativas.

Impresión:
Disminución significativa del derrame pleural derecho, de leve cuantía. Aterosclerosis coronaria.